Hallazgos:
Árbol traqueo-bronquial principal permeable. Pequeño granuloma calcificados. Linfonodo cisural derecho. Opacidad nodular de aspecto benigno en el segmento lateral del LII (imagen 199). Nódulo de 2-3 mm en el segmento lateral del LII (imagen 110). Bandas parenquimatosas densas en lóbulos inferiores. Aislado foco de enfisema centrolobulillar en lóbulo medio. Superficies pleurales y pericardio sin alteraciones. Grandes vasos mediastínicos de trayecto y calibre normales. Ateromatosis aórtica. Corazón de tamaño normal. No se observan linfonodos mediastínicos aumentados de tamaño. Esqueleto torácico sin lesiones traumáticas ni infiltrativas evidentes.

Impresión:
Pequeño nódulo pulmonar izquierdo de naturaleza indeterminada. Ateromatosis aórtica.